Informe de TC de tórax
Antecedentes: Control cáncer de testículo. Se cuenta con examen de 2017 para comparar.
Hallazgos: Vía aérea principal permeable. No se observa focos de condensación ni nódulos pulmonares sospechosos. Pequeño nódulo de 2 mm en el segmento anterior del lóbulo superior derecho, impresiona corresponda a impactación mucosa de la vía aérea distal (imagen 112). Superficie pleural lisa, sin derrame. Grandes vasos mediastínicos permeables y de calibre normal. Corazón de tamaño normal, no se observa derrame pericárdico. Tampoco se observaron adenopatías. Sin lesiones óseas de carácter agresivo.
Impresión diagnóstica: Sin evidencia de diseminación secundaria.